Informe de TC de tórax
Hallazgos: Vía aérea principal permeable. No se identifica focos de condensación ni nódulos pulmonares sospechosos. Nódulo calcificado en lóbulo inferior derecho, benigno. Superficies pleurales y pericardio sin alteraciones. Corazón de tamaño normal. Placas cálcicas en vasos coronarios. Grandes vasos mediastínicos de trayecto y calibre normales. No se observan linfonodos mediastínicos aumentados de tamaño. Pequeño linfonodo paracardíaco derecho de 4 mm. Esqueleto torácico sin lesiones infiltrativas evidentes. Signos de daño hepático crónico y esplenomegalia. Lesión focal hepática hipervascular en el segmento V-VI, compatible con diagnóstico de referencia. Varices esofágicas.
Impresión: Examen sin evidencia de diseminación intratorácica de primario conocido. Linfonodo paracardíaco derecho de 5 mm, inespecífico. Ateromatosis coronaria.